TC de tórax

Hallazgos:
Vía aérea principal permeable. Neumotórax laminar derecho. Tubo de drenaje pleural derecho con extremo distal en la región anteromedial del espacio pleural en el lóbulo superior. No se observa condensaciones. Atelectasia basal posterior derecha y atelectasias subsegmentarias basales izquierdas. No se observa nódulos sospechosos. Derrame pleural laminar derecho. Grandes vasos mediastínicos de calibre normal. Corazón de tamaño normal. No se observa adenopatías mediastínicas. Enfisema de partes blandas en pared torácica derecha. Fracturas costales no desplazadas que comprometen la cortical medial del quinto y séptimo arcos costales anteriores derechos, de aspecto reciente.

Impresión:
Mínimo hidroneumotórax derecho. Fracturas costales derechas no desplazadas.